INFORME DE TC DE TÓRAX

HALLAZGOS:
Árbol traqueo-bronquial principal permeable. Nódulo pulmonar en el segmento apical del lóbulo superior derecho, de bordes espiculados, realza con el medio de contraste y que produce retracción del parénquima adyacente, mide 27 mm de diámetro mayor. Múltiples nódulos de menor tamaño en ambos campos pulmonares (más de 20), que realzan con contraste, el de mayor tamaño a derecha mide 15 mm y se encuentra ubicada segmento anterior del lóbulo inferior (imagen 173). A izquierda de mayor tamaño mide 20 mm y se encuentra en segmento superior de la língula. Engrosamiento septal nodular bilateral mayor a derecha de predominio perihiliar y en el lóbulo inferior. Engrosamiento nodular pleural postero inferior derecho, de hasta 5 mm. Leve derrame pleural derecho. Corazón de tamaño normal. Pericardio sin alteraciones. Grandes vasos mediastínicos de trayecto y calibre normales. Múltiples placas de ateromas, algunas de ellas calcificadas en la aórta, raíz de vasos supraaórticos y arterias coronarias. Adenopatías hiliares derechas y subcarinales, esta última con centro hipodenso, miden hasta 14 mm en el eje menor. Masa osteolítica, de 30 mm en el cuerpo de la escápula izquierda. Espondilosis dorsal multisegmentaria. Incidentalmente se observan nódulos tiroideos bilaterales de hasta 17 mm.

IMPRESIÓN DIAGNÓSTICA:
Múltiples nódulos pulmonares bilaterales, el de mayor tamaño se encuentra en el segmento apical del lóbulo superior derecho, de aspecto neoplásico. Signos de linfangitis carcinomatosa y adenopatías mediastínicas. Leve derrame pleural derecho. Lesión osteolítica en la escápula izquierda compatible con implante. Ateromatosis de aorta y coronarias. Nódulos tiroideos Espondilosis dorsal.